Descripción de hallazgos:
Vía aérea central principal permeable. No identifico focos de condensación. Algunos pequeños nódulos sólidos que antes eran puntiformes, han aumentado discretamente de tamaño hasta 3mm, (por ejemplo en el LSD imagen 96, en LSI imagen 152, en segmento basal posterior del LII imagen 215 y en segmento basal anteromedial imagen 229). El resto de los pequeños nódulos bilaterales de entre 2 y 5 mm, permanecen estables (en pulmón derecho imágenes130, 159, 193, 206, 224, un nódulo en el segmento basal posterior del lóbulo inferior derecho de centro radiolúcido imagen 221 y en pulmón izquierdo imágenes 121, 141, 151, etc.) . Los nódulos pulmonares sólidos subpleurales en segmento apical del lóbulo superior derecho de 4 mm (imagen 58), en segmento apicoposterior de lóbulo superior izquierdo de 5 mm (imagen 82) y otro de 7 mm en el segmento basal posterior del lóbulo inferior derecho (imagen 228, también persisten sin cambios. No han aparecido nuevos nódulos. Superficies pleurales sin alteraciones. Corazón de tamaño normal. Leve cantidad de líquido pericárdico. Grandes vasos mediastínicos de calibre conservado. Reservorio de quimioterapia pectoral derecho, con extremo distal del catéter en vena cava superior. Placas parietales calcificadas en el arco aórtico y algunas hipodensas en aorta descendente. Tronco de la arteria pulmonar de calibre normal. No identifico linfonodos mediastínicos axilares ni hiliares mayores de 10 mm. Pequeñas lesiones escleróticas en cabeza humeral derecha y otra en cabeza humeral y escapular izquierdas, sin cambios.

Impresión:
Nódulos pulmonares de naturaleza indeterminada, estables en número y con discreto aumento de tamaño de algunos. Leve derrame pericárdico. Ateromatosis aórtica. Pequeñas lesiones escleróticas en esqueleto torácico, sin cambios.